INFORME DE TC DE TÓRAX

HALLAZGOS:
Árbol traqueo-bronquial principal permeable. Pulmones hiponsuflados, sin imágenes de condensación ni nódulos. Densidad difusa en vidrio esmerilado, dado por hipoventilación. Pericardio sin alteraciones. Derrame plural izquierdo laminar. Corazón de tamaño normal. Grandes vasos mediastínicos de trayecto y calibre normales, permeables. No se observan linfonodos mediastínicos aumentados de tamaño. Esqueleto torácico sin lesiones.

IMPRESIÓN:
Escaso derrame pleural izquierdo.